Hallazgos:
Tráquea y bronquios principales permeables, con secreciones que se movilizan con la tos. Bronquios de pared engrosada y con leve dilatación cilíndrica en ambos lóbulos inferiores, lóbulo superior derecho y lóbulo medio con impactación mucosa y numerosos nódulos con morfología de árbol en brote de predominio en la base derecha. Atelectasias subsegmentarias en ambos lóbulos inferiores, língula y lóbulo medio. Imagen espiculada, posiblemente cicatricial en el segmento basal posterior derecho de 17mm, algo más destacada que en estudio anterior. Nódulos pulmonares bilaterales, algunos calcificados, de hasta 4 mm, sin cambios significativos en comparación a examen previo. Engrosamiento pleural basal izquierdo con calcificaciones, de aspecto residual, sin cambios. Pericardio sin alteraciones. Corazón de tamaño normal. Grandes vasos mediastínicos de calibre y trayecto conservado. Calcificaciones parietales aórticas y en troncos supraaórticos. Linfonodos hiliares derechos, subcarinales y subaórticos de hasta 13 mm, algunos de ellos de mayor tamaño que en examen previo. Linfonodos axilares y cervicales inferiores aumentados de tamaño de hasta 15mm. Esqueleto torácico sin lesiones óseas infiltrativas.

Impresión:
Enfermedad de la vía aérea con bronquiectasias cilíndricas, impactación mucosa y nódulos en contexto de bronquiolitis infecciosa. Adenopatías mediastínicas, cervicales inferiores y axilares de leve mayor tamaño que en examen previo. Opacidad espiculada en el lóbulo inferior derecho, posiblemente cicatricial. Se sugiere controlar. Pequeños nódulos pulmonares bilaterales, sin cambios significativos en comparación a examen previo. Ateromatosis aórtica y de troncos supraaórticos.